TOMOGRAFÍA COMPUTADA DE TÓRAX

HALLAZGOS:
Árbol traqueo-bronquial principal permeable. Pulmones adecuadamente insuflados, sin imágenes de condensación ni nódulos sospechosos. Persisten las opacidades reticulares y en vidrio esmerilado periféricos, de predominio basal y las bronquiectasias por tracción, principalmente en las bases, sin panalización. Superficies pleurales sin alteraciones. Corazón aumentado de tamaño. Marcapasos bicameral en cavidades derechas. Pericardio sin alteraciones. Grandes vasos mediastínicos de trayecto conservado. Calcificaciones parietales aórticas y en arterias coronarias. Linfonodos mediastínicos de tamaño normal. Fracturas costales múltiples derechas antiguas. Pequeño nódulo tiroideo hipodenso de 7mm.

IMPRESIÓN:
Enfermedad pulmonar difusa con elementos de fibrosis. Ateromatosis aortocoronaria. Pequeño nódulo tiroideo.